TC DE TÓRAX

DESCRIPCIÓN DE HALLAZGOS:
Árbol tráqueo-bronquial principal permeable. Signos de lobectomía parcial superior derecha con pequeño remanente pulmonar atelectásico. Nódulos pulmonares bilaterales, destacando tres en el lóbulo superior izquierdo de 7 mm, dos de ellos de márgenes espiculados, no visibles en examen previo. Extensa masa sólida infiltrativa que compromete el mediastino, la región hiliar derecha, el lóbulo medio y el remante del lóbulo superior. Dicha masa produce leve disminución de calibre del bronquio fuente y del bronquio remanente del lóbulo superior y severa de la vena cava superior, con paso filiforme del medio de contraste hacia la aurícula derecha, asociado al desarrollo de circulación colateral. El cayado de la ácigos está aparentemente invadida por la masa. Adenopatías paratraqueales superiores derechas de hasta 12 mm e hiliares bilaterales de hasta 9 mm. Corazón de tamaño normal, con una relación VD/VI menor a 1. Aorta y tronco de arteria pulmonar de calibre normal. Leve derrame pleural derecho. Pequeño neumotórax residual derecho. Enfisema mediastínico y de las partes blandas de la pared torácica derecha leve. Discreto aumento de tamaño de la glándula tiroides.

IMPRESIÓN:
Masa neoplásica infiltrativa con compromiso mediastínico, hiliar y pulmonar derecho asociada a severa estenosis de vena cava superior. Adenopatías mediastínicas e hiliares bilaterales. Nódulos pulmonares bilaterales compatibles con implantes secundarios. Cambios postquirúrgicos y atelectasia en lóbulo superior derecho. Leve derrame plural derecho.